Descripción de hallazgos: Arbol tráqueo bronquial principal permeable. No se observan imágenes de condensación ni nódulos pulmonares sospechosos. No se observa derrame pleural ni neumotórax. Finas bandas atelectásicas bibasales. Pequeños nódulos pulmonares calcificados menores de 2 mm derechos, benignos. Nódulo de 5 mm paracisural derecho, pudiera corresponder a linfonodo intrapulmonar. No se observan linfonodos mediastínicos aumentados de tamaño. Grandes vasos mediastínicos de calibre normal, la aorta ascendente mide 26 mm y el tronco de la arteria pulmonar mide 25 mm. Ateromatosis cálcica de la subclavia derecha. Corazón de tamaño normal. No se observa derrame pericárdico. Pequeño foco esclerótico en el arco anterior de la tercera costilla, posiblemente foco de enostosis.
Impresión diagnóstica: Tomografía Computada de Tórax sin hallazgos significativos.